TC de tórax
Hallazgos: Árbol traqueo-bronquial principal permeable, con algunas secreciones bronquiales en la tráquea Leve enfisema centrolobulillar Quistes pulmonares enfisematosos, el de mayor tamaño de 18 mm, basal izquierdo (Serie 1, imagen 180) No se observa imágenes de condensación ni nódulos de aspecto sospechoso Pequeños granulomas calcificados bilaterales Superficies pleurales sin alteraciones, sin derrame. Corazón de tamaño normal, pericardio fino. Grandes vasos mediastínicos de trayecto y calibre conservados. Ateromatosis cálcica placas aórticas y de los vasos supra aórticos. No se observa linfonodos mediastínicos aumentado de tamaño. Pequeña hernia de Bochdalek derecha con contenido adiposo.
Impresión diagnóstica: Leve enfisema pulmonar. Ateromatosis calcificada aórtica y de los vasos supraaórticos.